TC de tórax
Hallazgos: Se alcanza adecuada opacificación de la arteria pulmonar, la cual se observa de calibre normal, sin imágenes sugerentes de trombos endoluminales a nivel proximal ni de sus ramas principales. La relación ventrículo derecho, ventrículo izquierdo es menor a 1. Corazón de tamaño normal. Aorta abdominal y vasos supraaórticos de calibre y configuración normal. No observo linfonodos mediastínicos mayores a 10 mm. Árbol traqueo bronquial de calibre y trayecto conservado. Pulmones adecuadamente expandidos, sin imágenes sugerentes de condensaciones, pequeño nódulo de 5 mms. en segmento basal posterior del lóbulo inferior izquierdo, de aspecto inespecífico. No observo derrame pleural ni neumotórax. Se identifica imagen quística de hasta 15 mms. en lóbulo tiroideo derecho.
Impresión: Examen negativo para TEC. Imagen quística del lóbulo tiroideo derecho que de estimarse necesario se sugiere complementar su estudio con ecotomografía tiroidea.